TC de tórax
Hallazgos: Vía aérea central principal permeable. Secreciones en tráquea y bronquio fuente derecho. Artefacto de movimiento respiratorio hacia las bases. Extensas áreas de opacidad en vidrio esmerilado en todos los campos pulmonares y focos de condensación de predominio periférico con mayor compromiso basal y posterior en ambos campos pulmonares. Algunas bronquiectasias e imágenes de impactación mucosa de la vía aérea distal, más evidentes en lóbulo medio y lóbulo inferior derecho. Superficies pleurales y pericardio sin alteraciones. Corazón de tamaño normal. Calcificaciones en vasos coronarios. Aorta torácica de calibre conservado, con calcificaciones parietales. Tronco de la arteria pulmonar de 24mm. No identifico adenopatías mediastínicas. Linfonodos hiliares bilaterales calcificados. Esqueleto torácico sin lesiones agresivas evidentes.
Impresión: Hallazgos altamente sospechosos de neumonia COVID 19. Bronquiectasias y signos de impactación mucosa de la vía aérea. Ateromatosis cálcica aortica y coronaria.